TC de tórax

Hallazgos:
Tráquea y bronquios principales permeables. En este examen persiste la disminución de volumen del campo pulmonar izquierdo, con ascenso del hemidiafragma y las atelectasias subsegmentarias en lóbulo inferior izquierdo y língula. No han aparecido imágenes de condensación, derrame pleural ni neumotórax. Tampoco hay cambios en el mínimo retículo subpleural en el aspecto anterior del lóbulo superior izquierdo. Nódulos pulmonares en el segmento anterior del lóbulo superior de 5 y 3 mm respectivamente, sin cambios (imágenes 68 y 110). Tampoco han variado los ubicados en el segmento anterior del lóbulo superior izquierdo (imagen 63) ni los de los segmentos lateral del lóbulo medio (imagen 110) y superior del lóbulo inferior izquierdo (imagen 78), ambos de 4 mm. No han aparecido nuevos nódulos. No se observa de derrame pleural ni neumotórax. Corazón de tamaño normal. Pericardio sin alteraciones. Grandes vasos mediastínicos de calibre y trayecto conservados. Aorta de calibre normal, con placas de ateroma calcificadas parietales. No se observan adenopatías mediastínicas ni axilares. El timo se observa de mayor tamaño que lo habitual para la edad del paciente, con reemplazo adiposo. Hacía anterior y superior, su contorno es parcialmente nodular y de límites imprecisos. Persiste en la imagen lítica de T3 sin variaciones. Clips metálicos de marcación en mama izquierda.

Impresión:
Signos de hiperplasia tímica con un contorno parcialmente nodular hacia superior. Lesión lítica en cuerpo vertebral dorsal. Mínimos cambios post actínicos pulmonares izquierdos. Resto sin nuevos hallazgos de relevancia que consignar.